TC de tórax

Hallazgos:
Árbol traqueo-bronquial principal permeable. Pulmones adecuadamente insuflados, sin imágenes e condensación ni nódulos. Dos nódulos de calcificados de 2 mm en el segmento anterior y apical del lóbulo superior derecho, sin cambios respecto a estudio previo. Superficies pleurales y pericardio sin alteraciones. Corazón de tamaño normal. Reservorio de quimioterapia en tejido subcutáneo infraclavicular izquierdo, con catéter subclavio ipsilateral con su extremo distal en vena cava superior. Grandes vasos mediastínicos de trayecto y calibre normales. No se observan linfonodos mediastinicos aumentados de tamaño. Nódulo tiroideo izquierdo de 4 mm. Esqueleto torácico sin lesiones de aspecto agresivo.

Impresión diagnóstica:
Examen sin evidencias de diseminación intratorácica. Nódulos pulmonares derechos de naturaleza benigna. Pequeño nódulo tiroideo izquierdo.